Informe de TC de tórax

Hallazgos:
Adecuada opacificación de la arteria pulmonar y sus ramas principales, no identificando defectos de llene sugerentes de tromboembolismo pulmonar. Corazón con signos de crecimiento ventricular izquierdo y cambios postquirúrgicos de revascularización miocárdica. Relación VD / VI menor de 1. Extensas calcificaciones en vasos coronarios. Leve dilatación de la aorta ascendente y del arco que miden 45 y 34 mm respectivamente. Resto de los segmento de aorta torácica de calibre conservado. Moderada calcificación parietal en todos sus y en troncos supraaórticos. Dilatación del tronco de la arteria pulmonar, que mide 36 mm. Superficie pleural y pericardio sin alteraciones. Vía aérea central principal permeable. Algunas dilataciones bronquiales hacia los lóbulos inferiores. Extensas opacidades en vidrio esmerilado bilaterales de predominio periférico y también de menor cuantía peribronquiales, con algunas bandas parenquimatosas subpleurales e imágenes de condensación hacia el aspecto posterior de los lóbulos inferiores. Adenopatiás hiliares bilaterales hasta 13 mm, posiblemente reactivas. Resto de linfonodos menores de 10 mm. Esqueleto torácico sin lesiones agresivas. Cambios degenerativos en columna dorsal. En segmentos visibles del abdomen se aprecien cálculos intravesiculares calcificados, esplenomegalia de 13 mm y algunos signos sugerentes de daño hepático crónico.

Impresión:
Estudio sin evidencia tromboembolismo pulmonar. Hallazgos pulmonares altamente sugerentes de neumonía covid 19. Dilatación del tronco de la arteria pulmonar, que puede traducir hipertensión pulmonar. Ateromatosis aórtica y leve dilatación de la aorta ascendente y del arco. Enfermedad ateromatosa coronaria y cambios postquirúrgicos de revascularización miocárdica. Signos de crecimiento ventricular izquierdo. Colelitiasis, signos sugerentes de daño hepático crónico y esplenomegalia.